Informe de TC de tórax
Hallazgos: Árbol traqueo-bronquial principal permeable. Presencia de dos pequeños divertículos traqueales, el mayor a izquierda, mide 14 mm, sin cambios respecto a estudio previo. Los cambios de aspecto secuelar en el lóbulo superior derecho, caracterizados por disminución de volumen de éste, condensación, bronquiectasias por tracción, bronquiolectasias y presencia de bronquiolitos, impresionan de similar cuantía, destacando hacia el aspecto más apical de dicho lóbulo una imagen redondeada con contenido hipodenso en el cual se identifican algunas burburjas en su interior. El lóbulo medio sin cambios significativos. En el lóbulo inferior derecho, impresiona haber aumento del componente fibrotico, con mayor representación de bronquiectasias por tracción y algunas imágenes de panalización. Destaca también, imágenes parchadas de condensación de distribución peribroncovascular, no evidentes en estudio previo. Se ha agregado también un componente difuso de vidrio esmerilado en este lóbulo, visible también en el lóbulo inferior contralateral y lingula. En el lóbulo superior izquierdo, con algunas imágenes parchadas de condensación. Hacia el lóbulo inferior izquierdo también ha aumentado también el componente fibrotico, reflejado en mayor representación de bronquiectasias y algunas áreas de panalización. Las superficies pleurales no demuestran cambios significativos. Ha aparecido derrame pericárdico leve. Corazón de tamaño normal. Dilatación del tronco de la arteria pulmonar, mide 33 mm. Aorta elongada, con calcificaciones a nivel del cayado aórtico. Adenopatías paratraqueales derechas, subcarinales, en ventana aorto pulmonar, peraesofágicas e hiliares, la mayoría presente en estudio previo. Reservorio subpectoral derecho, con su extremo distal a nivel de vena cava superior. Esqueleto torácico sin lesiones traumáticas ni infiltrativas evidentes.
Impresión: Enfermedad pulmonar difusa, que impresiona con progresión del componente fibrótico respecto a estudio previo La imagen apical en lóbulo superior derecha y las imágenes parchadas de condensación pueden tener un origen inflamatorio infeccioso. Correlacionar con exámenes de laboratorio y clínica. Dilatación del tronco de la arteria pulmonar, lo que puede traducir algún grado de hipertensión pulmonar. Adenopatías mediastinicas, inespecíficas, ya presentes en estudio de 2013. Derrame pericárdico leve.